Hallazgos:
Aorta torácica de calibre y trayecto conservados en todos sus segmentos. Medidas de la aorta: Segmento Medida (mm) Anillo valvular aórtico 21 x 15 Porción sinusal 29 x 31 x 31 Unión sino-tubular 26 x 26 Aorta ascendente proximal 32 x 32 Aorta ascendente distal 28 x 29 Arco aórtico transverso 28 x 26 Arco aórtico distal 24 x 25 Istmo 23 x 24 Aorta descendente 20 x 20 Tronco de la arteria pulmonar de 24 mm de diámetro. Corazón de tamaño normal. Linfonodos mediastínicos de tamaño normal. Superficies pleurales y pericardio sin alteraciones. No se observa derrame. Árbol traqueo-bronquial principal permeable. Pulmones sin imágenes de condensación ni nódulos sospechosos. Esqueleto torácico sin lesiones.

Impresión diagnóstica:
Examen sin hallazgos significativos.